Tomografía computada de tórax
Hallazgos: Árbol traqueo-bronquial principal permeable. No se observan imágenes de condensación Nódulos pulmonares solidos (2) en el segmento anterior del LSD (imagen 65 y 67), de forma triangular, miden 4 y 5 mm respectivamente, de aspecto no agresivo, con aspecto de linfonodos intrapulmonares y sin cambios. No han aparecido nuevos nódulos pulmonares mayores a 4 mm. Superficies pleurales, sin alteraciones. Corazón de tamaño normal, pericardio fino. Grandes vasos mediastínicos de trayecto y calibre normales. No se observan linfonodos mediastínicos aumentados de tamaño. Esqueleto torácico sin lesiones traumáticas ni infiltrativas evidentes.
Impresión diagnóstica: Sin hallazgos significativos.